TC DE TÓRAX
HALLAZGOS: Árbol traqueo-bronquial principal permeable, con algunas secreciones en el lumen de la tráquea. Moderado enfisema centrolobulillar y paraseptal bilateral. Opacidades reticulares y en vidrio esmerilado periféricas en los lóbulos inferiores y língula, asociadas a algunas bronquilectasias por tracción. Engrosamiento septal liso en el lóbulo superior derecho y mínimo en el LSI. Pulmones sin imágenes de condensación ni nódulos mayores de 4 mm. Derrame pleural laminar a derecha. Corazón de tamaño normal. Ateromatosis aorto-coronaria y de vasos supraaórticos. Trombosis de aspecto crónico del tercio medio y distal de la arteria subclavia derecha con gruesas calcificaciones. Masa sólida en el mediastino posterior en posición infracarinal de 83 x 41 x 109 mm en sus ejes transverso, anteroposterior y longitudinal respectivamente, de bordes poco definidos, de contornos lobulados, con finas calcificaciones centrales, que presenta realce heterogéneo, mayor a nivel capsular y con algunos finos tabiques, que desplaza las estructuras adyacentes, contactando ampliamente la cara posterior de bronquio intermedio y bronquio para el segmento superior del lóbulo inferior derecho, disminuyendo significativamente su lumen, también contactando la aurícula izquierda, la vena pulmonar inferior derecha, el esófago, la aorta descendente, la vena ácigos y los cuerpos vertebrales, sin un claro plano de clivaje, pero sin signos categóricos de infiltración. No se observa extensión a los canales foraminales ni compromiso sustitutivo de los cuerpos vertebrales. Existe una lesión nodular de similares características en relación a las estructuras broncovasculares para el segmento medial del lóbulo medio, comprimiendo la vena pulmonar superior derecha, mide 14 mm. Otras dos lesiones nodulares de similares características en ubicación paraesofágica inferior de 28 y 20 mm respectivamente, que podrían corresponder a lobulaciones de la masa principal. No se observan lesiones traumáticas ni sustitutivas del esqueleto toráxico. Linfonodos mediastínicos de hasta 10 mm, el mayor paratraqueal inferior derecho con calcificaciones gruesas. Tiroides con dos imágenes nodulares hipodensas de hasta 6 mm. Calcificaciones mamarias bilaterales, mayores a izquierda.
IMPRESIÓN: Masa sólida del mediastino posterior, según lo descrito, de aspecto neoplásico. Engrosamiento septal del lóbulo superior derecho, inespecífico, pudiera corresponder a edema o a linfangitis. Derrame pleural laminar derecho. Enfisema pulmonar asociado a signos de fibrosis pulmonar. Trombosis de aspecto crónico de arteria subclavia derecha. Ateromatosis aortocoronaria y de vasos supraaórticos.